Informe de TC de tórax
Hallazgos: Se logra adecuada opacificación de la arteria pulmonar, la que se observa aumentada de calibre, mide 32mm de diámetro en el tronco principal. No hay defectos de llene sugerentes de tromboembolismo. Traquea y bronquios principales permeables. Campos pulmonares regularmente insuflados. Atelectasias lineales bibasales, mayor a izquierda. Tenues opacidades en vidrio esmerilado en segmentos posteriores bilaterales. No se observa derrame pleural ni neumotórax. Linfonodos mediastínicos de tamaño dentro de límite normal. Corazón aumentado de tamaño en forma global, en especial de la aurícula derecha. Relación entre ventrículo derecho/ventrículo izquierdo menor a 1. Leve derrame pericardico. Venas hepáticas con reflujo de contraste en fase arterial. Marcapaso pectoral izquierdo.
Impresión: Examen sin evidencias de tromboembolismo pulmonar. Cardiomegalia con signos de hipertensión pulmonar y leve derrame pericárdico. Opacidades parenquimatosas bilaterales, inespecíficas.